HALLAZGOS:
Extenso aumento de volumen y densidad del tejido adiposo del compartimento carotideo y mediastino supraaórtico lateralizado a derecha, que desplaza hacia la izquierda la tiroides y hacia anterior la vena yugular interna, con aspecto sugerente de una infiltración hemática, asociado a un foco de medio de contraste de aproximadamente 6 mm, ubicado entre el tronco braquiocefálico y la carótida derecha, con aspecto de una pequeña extravasación de contraste. La vena yugular interna derecha tiene un flujo filiforme a nivel de la confluencia, adecuada permeabilidad de las venas subclavia derecha, tronco venoso izquierdo y vena cava superior. Aorta torácica y arteria pulmonar de calibre normales. Tubo traqueal bien posicionado, con extremo distal cercano a la carina. Bronquios principales permeables. Valoración del parénquima pulmonar limitada por artefacto de movimiento respiratorio. En estas condiciones se reconoce enfisema pulmonar leve. Extensos focos de condensación con disminución de volumen que comprometen segmentos basales de los lóbulos inferiores, engrosamiento del intersticio axial y escasos septos interlobulillares engrosados. No observo neumotórax. Linfonodos de hasta 10 mm en la región subcarinal. No observo derrame pericárdico.

IMPRESIÓN:
Los hallazgos descritos a nivel de la región cervical inferior derecha y mediastino supraaórtico sugieren un pequeño foco de extravasación de medio de contraste con infiltración hemática de los tejidos blandos adyacentes, rodeando especialmente a la vena yugular interna derecha. Focos de condensación y atelectasia de predominio bibasal bilateral. Signos de edema pulmonar intersticial. Ateromatosis aórtica.